TC de tórax
Hallazgos: Traquea y bronquios permeables, de calibre normal. Parénquima pulmonar de estructura conservada sin focos de condensación ni nódulos. No se observa derrame pleural. Grandes vasos de trayecto y calibre conservado. Corazón de tamaño normal. Pericardio sin alteraciones. Linfonodos hiliares, mediastínicos y parietales normales.
Impresión diagnóstica: Examen sin evidencias de diseminación secundaria en el tórax.